Informe de TC de tórax
Hallazgos: Traquea y bronquios permeables y de calibre normal. Dos nódulos de 2 mm. en el segmento ápico posterior del lóbulo superior izquierdo. Nódulo calcificado de 12 mm. en el segmento lateral del lóbulo inferior derecho. Granuloma calcificado de 4 mm. en el segmento posterior del lóbulo inferior derecho. Superficies pleurales normales. Grandes vasos de configuración y calibre conservado. Corazón de tamaño normal. Linfonodos mediastínicos normales. Linfonodo hiliar derecho calcificado. En la cadena yugular izquierda inferior se observan dos linfonodos aumentados de tamaño de 9 mm.
Impresión diagnóstica: Nódulos calcificados derechos benignos. Pequeños nódulos en el lóbulo superior izquierdo de naturaleza indeterminada. Linfonodos cervicales bajos izquierdos levemente aumentados de tamaño.